Hallazgos:
Árbol tráqueo-bronquial principal permeable. Tubo traqueal bien posicionado. Ha disminuido muy significativamente el derrame pleural derecho, persiste solo derrame laminar izquierdo. Drenaje tipo pigtail en tejido blando extratoracico del dorso a derecha. Se observa reexpansión parcial de ambos pulmones, especialmente a derecha, persistiendo algunos focos de condensación y atelectasia, especialmente en ambos lóbulos inferiores. Atelectasias subsegmentarias del lóbulo medio y la língula. Grandes vasos mediastínicos de trayecto y calibre normal. Corazón de tamaño normal. Tubo endotraqueal a 23 mm de la carina. Catéter yugular interno derecho con extremo distal en la vena innominada ipsilateral. Sonda esofágica con extremo distal en estómago.

Impresión diagnóstica:
Resolución del derrame pleural derecho. Focos de condensación y atelectasia de ambos pulmones en disminución. Drenaje percutáneo en situación extratoracico inferior derecho. Resto sin variación.